Descripción de hallazgos: Tráquea y bronquios principales permeables. Nódulo no calcificado de 4 mm en el lobulo superior derecho sin variaciones . Engrosamiento focal pleural en la base derecha sin variación. Grandes vasos de configuración y calibre normal. Ateromatosis aórtica. No se observan linfonodos hiliares o mediastínicos aumentados de tamaño, sólo un linfonodo prominente paraaórtico izquierdo, de 8 mm, sin variación. Cateter de quimioterapia con su extremo distal en vena cava superior.
Impresión: Control Ca de colon. Nódulo pulmonar derecho sin cambios.